TC DE TÓRAX
HALLAZGOS: Árbol traqueo bronquial principal permeable. No se observan imágenes de condensación ni nódulos sospechosos. Derrame pleural laminar derecho. No se observan linfonodos mediastínicos aumentados de tamaño. Corazón de tamaño normal. Leve cantidad de derrame pericárdico. Grandes vasos mediastínicos de trayecto y calibre normal, permeables. Esqueleto torácico normal. Pequeños nódulos hipodensos tiroideos, el mayor en el lóbulo derecho que mide 6 mm.
IMPRESIÓN: Derrame pericárdico leve. Derrame pleural laminar derecho.